Tomografía computada de tórax

Hallazgos:
Árbol traqueo-bronquial principal permeable. Opacidades en vidrio esmerilado de morfología pseudonodular, con distribución periférica y peribroncovascular, que compromete todos los lóbulos pulmonares. Pequeño quiste aéreo en el aspecto basal del segmento anterior del LSD. No se identifican nódulos sospechosos mayores a 5 mm. Superficies pleurales y pericardio sin alteraciones. Corazón de tamaño normal. Grandes vasos mediastínicos de trayecto y calibre normales. No se observan linfonodos mediastínicos mayores a 10 mm. Espondilosis dorsal. Esqueleto torácico sin lesiones traumáticas ni de aspecto agresivo.

Impresión:
Hallazgos altamente sugerentes de neumonía por COVID-19. Espondilosis dorsal.